Informe de TC de tórax
Hallazgos: Vía aérea central permeable. Estructuras vasculares mediastínicas de calibre normal. Calcificaciones parietales aórticas. No se observa linfonodos mediastínicos aumentados de tamaño. Corazón de tamaño normal. Pericardio fino. Calcificaciones en arterias coronarias. No se observan nódulos pulmonares sospechosos. Pequeño nódulo en la cisura menor, con aspecto de linfonodo intrapulmonar, de 6 mm de diámetro. Pequeñas calcificaciones en ambos lóbulos inferiores.
Impresión: Sin evidencia de diseminación intratorácica de su enfermedad de base. Ateromatosis cálcica aórtica y coronaria.